TC de tórax
Hallazgos: Vía aérea principal permeable, con engrosamiento difuso de las paredes bronquiales. No se observa focos de condensación ni nódulos pulmonares de carácter sospechoso. No se observa derrame pleural. La aorta ascendente mide 41 mm. No se observa calcificaciones parietales en la aorta torácica. Corazón algo aumentado de tamaño. Calcificaciones en arterias coronarias y en el anillo mitral. No se observa derrame pericárdico. No se identifica adenopatías. Esqueleto torácico sin lesiones traumáticas o infiltrativas.
Impresión: Ateromatosis coronaria. Leve dilatación de aorta ascendente. Cardiomegalia leve.